Informe de TC de tórax
Hallazgos: Examen técnicamente adecuado, con buena opacificación de la arteria pulmonar y sus ramas, con artefacto de movimiento hacia ambas bases de predominio izquierdo. Dudoso defecto de llene en la rama arterial para el segmento basal posterior izquierdo, que puede corresponder a trombo o a artefacto por movimiento. Tronco de la arteria pulmonar de 32 mm de diámetro. Resto de los grandes vasos mediastínicos sin alteraciones. Ateromatosis aórtica, coronaria y de troncos supraaórticos. Cámaras cardiacas aumentadas de tamaño a expensas principalmente de ambas aurículas, con relación VD/VI < 1. Calcificación del anillo valvular aórtico. No se observan linfonodos mediastínicos aumentados de tamaño. Pericardio sin alteraciones. Derrame pleural derecho laminar. Árbol traqueo-bronquial principal permeable. Pulmones sin imágenes de condensación ni nódulos mayores de 5 mm. Atelectasia parcial de en el lóbulo medio y segmentos basales posteriores derechos. Esqueleto torácico sin lesiones destructivas ni infiltrativas evidentes. Imagen sugerente de divertículo esofágico. Varices periesofágicas. Signos de daño hepático crónico y hepatectomía derecha. Lesión focal hepática hipovascular en el domo hepático.
Impresión: Dudoso defecto de la arteria para segmento basal posterior izquierdo que puede deberse a trombo o a artefacto de movimiento. Derrame pleural derecho laminar. Atelectasia parcial lóbulo medio y segmento basal posterior derecho. Leve dilatación del tronco de la arteria pulmonar. Ateromatosis aortocoronaria y de troncos supraaórticos. Cardiomegalia.